Informe de TC de tórax

Hallazgos:
Vía aérea principal permeable. En el presente examen se aprecia menor tamaño y densidad de la opacidad mal delimitada en vidrio esmerilado de la periferia del segmento superior del LID. Ha aparecido una condensación periférica con un halo en vidrio esmerilado en el aspecto medial del segmento basal posterior del mismo lóbulo. Superficies pleurales y pericardio sin alteraciones. Corazón de tamaño normal. Calcificación de vasos coronarios. Grandes vasos mediastínicos de calibre normal, permeables. Ateromatosis del cayado aórtico. No se observa linfonodos mediastínicos aumentados de tamaño. Se observa múltiples lesiones líticas, mal delimitadas, que comprometen cuerpos vertebrales dorsales y elementos posteriores, esternales y costales, sin cambios significativos.

Impresión:
Disminución del foco en vidrio esmerilado del LID y aparición de una condensación periférica del segmento basal del mismo lóbulo. Estos hallazgos podrían estar presentes en un contexto inflamatorio. Compromiso óseo, posiblemente secundario, sin cambios significativos.